TOMOGRAFÍA COMPUTADA DE TÓRAX

HALLAZGOS:
Se obtuvo adecuada representación del territorio arterial pulmonar. El tronco de la arteria pulmonar mide 2.8 cm. Se observa defecto de llene que ocupa completamente el lumen de la arteria interlobar derecha y se extiende hacia ramas segmentarias basales, y un defecto parcial en la arteria interlobar izquierda . Parénquima pulmonar muestra una opacidad periférica hipodensa del segmento basal posterior y lateral del lóbulo inferior derecho asociado a leve derrame pleural ipsilateral compatible con infarto. Leve derrame pleural izquierdo. La relación de diámetro entre ventrículo derecho y ventrículo izquierdo es menor a 1. No observo derrame pericárdico. No observo adenopatías mediastínicas. La aorta torácica de calibre normal presenta abundantes placas de ateroma especialmente en el arco, las que presentan superficie irregular. En el parénquima pulmonar se observa una banda atelectásica del lóbulo inferior izquierdo.

IMPRESIÓN DIAGNÓSTICA:
Tromboembolismo pulmonar bilateral. No hay signos de sobre carga del ventrículo derecho. Imagen compatible con un infarto pulmonar de segmentos basales del lóbulo inferior derecho. Acentuada ateromatosis del arco aórtico con placas de aspecto vulnerable.